Informe de TC de tórax
Hallazgos: Árbol traqueo bronquial permeable. No se observan condensaciones. Pequeños nódulos, uno en el segmento apical del lóbulo superior derecho y otro en relación a la cisura menor, que miden aproximadamente 4 mm (imagen 30 y 128). Atelectasias subsegmentarias basal izquierda. Superficies pleurales y pericárdico sin alteraciones. Corazón de tamaño normal. Calcificación en la válvula aórtica Grandes vasos mediastínicos de calibre y trayecto normal. Linfonodos mediastínicos menor de 10 mm. Discontinuidad de los bordes diafragmáticos compatible con hernia de bochladek. Esqueleto óseo sin lesiones traumáticas ni infiltrativas. Espondilosis dorsal media.
Impresión: Pequeños nódulos derechos inespecíficos. Valvulopatía aórtica. Hernia de Bochladek bilateral.